TC de tórax
Hallazgos: Examen técnicamente adecuado, con buena opacificación de la arteria pulmonar y sus ramas. No se observan defectos de llene en el árbol arterial pulmonar compatibles con trombos. Tronco de la arteria pulmonar de 37 mm de diámetro. Severa cardiomegalia global, con predominio de las cámaras cardíacas izquierdas. Placas de ateroma mixtas de la aorta torácica, vasos supraaórticos y arterias coronarias. No se observan linfonodos mediastínicos aumentados de tamaño. Superficies pleurales y pericardio sin alteraciones. Árbol traqueo-bronquial principal permeable. Leve engrosamiento de las paredes bronquiales bilaterales, de predominio en los lóbulos inferiores y lóbulo medio. En el segmento anterior de lóbulo superior derecho se asocia a tapones mucosos y nódulos centro lobulillares. Atelectasia subsegmentaria basal izquierda y de la língula. No se identifican focos de condensación. Nódulo pulmonar de 7 mm en el en lóbulo superior derecho (imagen 121). El segmento basal lateral del lóbulo inferior derecho se identifica otro pequeño nódulo de 2 mm (imagen 218). Esqueleto torácico sin lesiones de aspecto agresivo.
Impresión: Examen sin evidencias de tromboembolismo pulmonar. Engrosamiento de las paredes bronquiales asociados a algunos nódulos centrolobulillares, posiblemente en contexto de enfermedad de la vía aérea, de aspecto inflamatorio - Infeccioso. Nódulos pulmonares derechos, inespecíficos. Severa cardiomegalia. Ateromatosis aórtica, de vasos supraaórticos y arterias coronarias. Aumento del calibre del tronco de la arteria pulmonar.